Tomografía computada de tórax

Hallazgos:
Árbol traqueo-bronquial principal permeable. No se observa focos de condensación. Tampoco hay nódulos de aspecto sospechoso. No se observa engrosamiento ni derrame pleural. Tampoco hay signos de neumotórax. Corazón de tamaño normal. No se identifica engrosamiento ni derrame pericárdico. Grandes vasos mediastínicos de trayecto y calibre conservados. No se visualizan adenopatías hiliares ni mediastínicas. Pequeña hernia hiatal. Esqueleto torácico sin evidencia de lesiones óseas traumáticas ni destructivas.

Impresión:
Examen sin evidencia de metástasis de primario conocido.